Tomografía computada de tórax

Antecedentes clínicos:
Sospecha de tromboembolismo pulmonar crónico de, enfermedad renal crónica en hemodiálisis, miotonía congénita. Se cuenta con tomografía reciente del 20 de agosto.

Hallazgos:
Adecuado contraste de la arteria pulmonar y sus ramas. No se observa defectos de llene sugerentes de trombos agudos ni crónicos. Tronco de la arteria pulmonar de calibre aumentado, mide 33 mm. Las ramas pulmonares centrales también están dilatadas y luego presentan tortuosidad y amputación brusca. Corazón con dilatación de las cámaras derechas y aumento de grosor de la pared del VD, su pared lateral mide 7 mm. Calcificación del anillo mitral y de plano valvular aórtico. Calcificaciones en arterias coronarias. No se observa derrame pericárdico. Aorta torácica de calibre normal, con calcificaciones parietales, así como en los troncos supraaórticos. No se observa derrame pleural. Linfonodos paratraqueales inferiores derechos aumentados de tamaño hasta 14 mm. Hernia hiatal por deslizamiento. Sonda enteral avanzada a abdomen. Catéteres yugulares bilaterales con extremo distal en vena cava superior. Bandas atelectásicas bibasales. Vía aérea principal permeable, con algunas secreciones en la tráquea. No se observa focos de condensación ni nódulos de carácter sospechoso. Esqueleto torácico sin lesiones infiltrativas. Severa dilatación de la vía biliar intra y extrahepática.

Impresión:
Sin evidencias de tromboembolismo pulmonar. Signos de hipertensión pulmonar. Ateromatosis aortocoronaria. Adenopatías mediastínicas derechas, inespecíficas. Atelectasias bibasales. Hernia hiatal.